TC de tórax

Hallazgos:
Artefacto de movimiento que limita la calidad del examen. Árbol traqueo-bronquial principal permeable. No se observan imágenes de imágenes de condensación ni nódulos sospechosos. Opacidades reticulares subpleurales bilaterales, en zonas declive, inespecíficas. Superficies pleurales y pericardio sin alteraciones. Corazón de tamaño normal. Grandes vasos mediastínicos de trayecto normal. Ateromatosis mixta aórtica, predominantemente hipodensas, con algunas irregulares en arco aórtico y aorta descendente. No se observan linfonodos mediastínicos aumentados de tamaño. Esqueleto torácico sin lesiones traumáticas ni infiltrativas evidentes.

Impresión diagnóstica:
Ateromatosis mixta aórtica, con placas hipodensas irregulares en arco aórtico y aorta descendente.